Tomografía computada de tórax
Hallazgos: En relación al examen previo no se evidencia crecimiento ni disminución de tamaño de los nódulos, como tampoco aparición de nuevas lesiones. Nódulo en segmento apical del LSD de 4mm, dos en el anterior del LSD de 6mm y 5.5 mm, uno en el lateral del LM 3,5mm, dos en el apicoposterior del LSI de 3 mm y 3mm y en la língula de 2 mm. En las regiones inferiores se observan signos de una leve enfermedad pulmonar intersticial, caracterizado por opacidades reticulares de predominio periférico. Superficies pleurales normales. Grandes vasos mediastínicos de configuración y calibre conservado. Corazón de tamaño normal. No se observa linfonodos hiliares o mediastínicos aumentados de tamaño. Catéter de quimioterapia con extremo en vena cava superior.
Impresión: Control de nódulos pulmonares sin cambios en relación a examen previo. Signos de leve enfermedad pulmonar intersticial basal.